TC de tórax
Hallazgos: Árbol traqueo-bronquial principal permeable. Nódulo sólido pulmonar de 10 mm en el segmento basal medial del lóbulo inferior derecho, que muestra cavitación y tenue halo incompleto en vidrio esmerilado. Dos pequeños focos de vidrio esmerilado en el aspecto posterior del segmento apical del lóbulo superior derecho, inespecíficos. Pequeño nódulo de 3 mm en segmento ápico posterior de lóbulo superior izquierdo (imagen 119). Superficie pleural y pericardio sin alteraciones. Corazón de tamaño normal. Grandes vasos mediastínicos de trayecto y calibre normal. No se identifican linfonodos mediastínicos mayores de 10 mm. Adenopatías axilares bilaterales mayores a izquierda, con una de mayor tamaño y alargada que mide 39 x 14mm. No se observan lesiones óseas de aspecto agresivo. Catéter venoso central izquierdo con extremo distal en vena cava superior.
Impresión: Nódulo cavitado con tenue halo en vidrio esmerilado, que dado antecedentes puede ser de origen inflamatorio infeccioso (considerar aspergilosis angioinvasiva). Pequeño nódulo pulmonar izquierdo. Adenopatías axilares bilaterales mayores a izquierda.